Tomografía computada de tórax

Hallazgos:
Árbol tráqueo-bronquial principal permeable. Grandes vasos mediastínicos de trayecto y calibre normal. Placas de ateroma calcificadas en la aorta. Pulmones bien insuflados, el nódulo sólido de 18 x 11 mm, de bordes irregulares en segmento apical del LSD ha disminuido de tamaño, actualmente mide 13 x 8 mm (imagen 95), se mantiene la leve retracción de la pleura mediastínica. Ya no se observa el nódulo de 4 mm en segmento posterior de LSD. Persisten los múltiples pequeños nódulos sólidos bilaterales de distribución aleatoria, sin cambios significativos. Han aumentado de tamaño los nódulos sólido ubicados en el segmento basal lateral del lóbulo inferior izquierdo, mide 6 mm (imagen 256, previo 25 mm) y en el segmento basal posterior del lóbulo inferior derecho y de 4 mm (imagen 267, previo 3 mm) No se observa derrame pleural. No se observa adenopatías mediastínicas. Linfonodo mediastínico paratraqueal derecho calcificado. Dilatación de la aurícula izquierda. Calcificaciones en el plano valvular aórtico y en las arterias coronarias. Cambios degenerativos columna dorsal y leve acuñamiento anterior del séptimo cuerpo vertebral dorsal. Pequeña hernia hiatal por deslizamiento.

Impresión:
Nódulo sólido del LSD que ha disminuido de tamaño. Leve aumento de tamaño de 2 nódulos basales y estabilidad en tamaño y número de los restantes nódulos. Ateromatosis aórtica y coronaria. Hernia hiatal. Leve acuñamiento dorsal medio. Leve dilatación de aurícula izquierda.